Descripción de hallazgos:
Árbol traqueo-bronquial principal permeable No se observan imágenes de condensación ni nódulos mayores de 4 mm Patrón reticular periférico en ambos lóbulos inferiores, compatibles con hipoinsuflación. Bandas atelectásicas subsegmentarias bibasales. Escasas opacidades en vidrio esmerilado en la base izquierda. Superficies pleurales y pericardio sin alteraciones. Corazón de tamaño aumentado Aorta torácica de calibre y trayecto normal, con calcificaciones en segmento ascendente, arco aórtico, descendente y ramas supra-aórticas. Calcificación arterias coronarias. Tronco arteria pulmonar de 33 mm. Sin evidencia de linfonodos mediastínicos aumentados de tamaño. Tiroides de tamaño normal Esqueleto torácico con cambios degenerativos, sin evidencia de lesiones traumáticas ni infiltrativas evidentes Masa renal derecha

Impresión diagnóstica:
Bandas atelectásicas bibasales mayor izquierda. Escasas opacidades en vidrio esmerilado basal izquierda que podría ser de origen inflamatorio. Dilatación tronco arteria pulmonar. Ateromatosis aórtica.